Antecedentes clínicos: Esplenectomizado. 1 semana evolucion de faringoamigdalitis. Obs bacteriana. Dolor torácico ayer y persistencia de fiebre. Evaluar mediatinitis.
Hallazgos: Árbol traqueobronquial principal permeable. No se identifica foco de condensación ni nódulos sospechosos. Superficies pleurales y pericárdicas sin alteraciones. Grandes vasos mediastínicos de calibre y trayecto normales. No se identifican adenopatías mediastínicas ni hiliares. Mediastino sin cambios inflamatorios. Corazón de tamaño normal. No se identifica lesiones torácicas óseas traumáticas ni destructivas.
Impresión: Examen sin hallazgos patológicos.